INFORME DE TC DE TÓRAX
HALLAZGOS: Árbol tráqueo-bronquial principal permeable. Grandes vasos mediastínicos de trayecto y calibre normal. Placas pleurales calcificadas bilaterales en segmentos anteriores de ambos lóbulos superiores. Nódulo pulmonar de 3 mm en el segmento apical del lóbulo superior derecho, sin cambios . Leve enfisema paraseptal, de predominio en lóbulos superiores. Bandas atelectásicas en la base izquierda. No se observa derrame pleural. No se observa linfonodos mediastínicos aumentados de tamaño. Linfonodos paracardiacos derechos sin cambios. Linfonodo en cadena mamaria interna izquierda de 7mm, que se visualiza en examen previo, sin cambios. Corazón de tamaño normal. Ateromatosis aórtica. Hernia hiatal por deslizamiento. Reservorio de quimioterapia derecho con catéter ingresado por vía subclavia derecha, con extremo distal en vena cava superior. No se observan lesiones óseas.
IMPRESIÓN DIAGNÓSTICA: Control Ca periampular, sin cambios significativos respecto a TC previa.